HALLAZGOS: Árbol traqueo-bronquial principal permeable. Algunas opacidades lineales irregulares intralobulillares basales y periférico, algo mayores a derecha, sin cambios. No se observa panalización. Nódulo de 5 mm en el segmento apico-posterior del lóbulo superior izquierdo (imagen 88) sin cambios. Bandas parenquimatosas densas basales izquierdas. Engrosamientos pleurales apicales mayores a derecha, de aspecto cicatricial. Pericardio sin alteraciones. Corazón de tamaño normal. Calcificación a nivel de la válvula aortica. Grandes vasos mediastínicos de trayecto y calibre normales. No se observa linfonodos mediastínicos aumentados de tamaño. Esqueleto torácico sin lesiones infiltrativas evidentes. Leve disminución de altura de la plataforma superior de L1.
IMPRESIÓN DIAGNÓSTICA: Nódulo pulmonar izquierdo de naturaleza indeterminada, sin cambios significativos. Signos de enfermedad intersticial leve, sin cambios.